HALLAZGOS: Artefacto de movimiento respiratorio. Vía aérea central principal permeable. Secreciones traqueales adheridas a la pared y algunas imágenes de impactación mucosa de la vía aérea periférica en lóbulos inferiores. No identifico focos de condensación. Banda atelectásica del segmento basal. posterior del lóbulo inferior izquierdo. Nódulo sub pleural lingular de 5 mm (imagen 142). Superficies pleurales y pericardio sin alteraciones. Grandes vasos mediastínicos de calibre y trayecto conservados. Tronco de la arteria pulmonar de 27 mm. En este estudio no angiográfico se identifican defectos de llene central en ramas de la arteria pulmonar para el segmento basal posterior del lóbulo inferior izquierdo y otro dudoso para la língula. Corazón de tamaño normal, sin signos de sobrecarga ventricular derecha. Linfonodos axilares y mediastínicos menores de 10 mm. Algunos linfonodos prevasculares de hasta 8 mm. Esqueleto torácico sin lesiones de agresivas evidentes..
IMPRESIÓN DIAGNÓSTICA: Signos de tromboembolismo pulmonar segmentario de aspecto reciente y baja carga embólica, sin signos de sobrecarga ventricular derecha. Pequeño nódulo subpleural lingular, inespecífico.